TC de tórax

Descripción de hallazgos:
Tráquea y bronquio principal permeable. Estructuras mediastínicas de trayecto y calibre normales. No se observa linfonodos mediastínicos aumentados de tamaño. Corazón de tamaño normal. Pericardio fino. La opacidad focal del segmento basal posterior del lóbulo inferior izquierdo ha disminuido de grosor e impresiona como una banda atelectásica subsegmentaria. Se asocia a impactación mucosa de bronquios subsegmentarios proximales.

Impresión:
Banda atelectásica subsegmentaria en el LI izquierdo, asociada a impactación mucosa de bronquios subsegmentarios.